Hallazgos: Artefacto por movimiento respiratorio, que degrada la calidad del estudio. Vía aérea principal permeable. No se observa focos de condensación ni nódulos pulmonares sospechosos. Pequeños engrosamientos pleurales y bandas parenquimatosas apicales bilaterales, de aspecto residual. Atelectasias subsegmentarias bibasales. No se observa derrame pleural. Superficies pleurales lisas. Grandes vasos mediastínicos permeables. Aumento de calibre de la aorta ascendente hasta 40 mm. Placas de ateroma parietales calcificadas aórticas y en troncos supraaórticos, los que se encuentran elongados. Corazón de tamaño conservado. Calcificaciones coronarias. No se observa adenopatías mediastínicas. Acuñamiento de cuerpos vertebrales T3, T9 y L1. Aerobilia y drenaje biliar interno.